TC de tórax
Hallazgos: Árbol traqueo-bronquial principal permeable. No identifico imágenes de condensación. Nódulo sólido, ovalado de 7 mm, en unión de segmentos anterior y posterior del lóbulo superior derecho ( imagen 133). En el lóbulo medio se identifican otros dos nódulos sólidos, de morfología poligonal de 6 y 7 mm ( imagen 190 y 208). También son visibles algunos nódulos calcificados en forma bilateral, menores de 5 mm. No hay derrame pleural y pericárdico. Corazón de tamaño normal. Grandes vasos mediastínicos de trayecto y calibre normales. Escasa ateromatosis aórtica. No identifico adenopatías mediastínicas ni hiliares. Esqueleto torácico sin lesiones de aspecto agresivo. Nódulo tiroideo derecho hipodenso de 10 mm.
Impresión diagnóstica: Nódulos pulmonares derechos, indeterminados. Nódulo tiroideo, inespecífico.